Tomografía computada de tórax
Hallazgos: Tubo traqueal a 2 cm de la carina. Bronquios permeables y de calibre normal. Condensación y atelectasia de ambos lóbulos inferiores, sin cambios al comparar con estudio previo. No se han agregado otras opacidades pulmonares. Grandes vasos de configuración y calibre conservado. Corazón de tamaño normal. Pericardio sin alteración. Vía venosa subclavia derecha con extremo insinuado en aurícula. Sonda enteral avanzada hacia el abdomen. Linfonodos mediastínicos de tamaño normal.
Impresión: Condensación y atelectasia de ambos lóbulos inferiores, sin cambios al comparar con estudio anterior. Tubo traqueal en posición baja.